TC de tórax
Hallazgos: Árbol tráqueo-bronquial principal permeable. Grandes vasos mediastínicos de trayecto y calibre normal. Pulmones, sin imágenes de condensación. Se observan al menos tres nódulos pulmonares sólidos derechos, el mayor de ellos de base pleural de 8 mm en el segmento postero lateral del lóbulo inferior derecho. No se observa derrame pleural. No se observa linfonodos mediastínicos aumentados de tamaño. Corazón de tamaño normal. En el esófago cervical se observa una imagen hiperdensa intraluminal, que determina engrosamiento de la pared en su aspecto anterior. No se observa aire extraluminal ni colecciones adyacentes. Esqueleto óseo sin lesiones de aspecto agresivo.
Impresión diagnóstica: Cuerpo extraño en el esófago cervical, sin signos de complicación actual. Nódulos pulmonares de origen indeterminado.